TC de tórax
Descripción de hallazgos: Examen técnicamente adecuado, con buena opacificación de la arteria pulmonar y sus ramas. Defecto de llene y aumento de calibre del origen de la arteria pulmonar lobar inferior izquierda, con extensión al aspecto proximal de las ramas para los segmentos basales posterior y anteromedial. No se observan signos sobrecarga del VD ni imágenes categóricas de infarto pulmonar. Pequeña opacidad focal mal delimitada en segmento posterior del lóbulo superior derecho, no evidente en tomografía previa, posiblemente de origen inflamatorio - Infeccioso. El tronco de la arteria pulmonar mide 25 mm de diámetro. Grandes vasos mediastínicos trayecto y calibre normales. Cámaras cardiacas de tamaño conservado, con relación VD/VI < 1. Superficies pleurales y pericardio sin alteraciones. Vía aérea principal permeable. Atelectasias subsegmentarias basales bilaterales, asociado a focos de vidrio esmerilado bibasales que pueden estar en el contexto de hipoventilación. No se observan linfonodos mediastínicos aumentados de tamaño. No se identifican lesiones óseas traumáticas ni destructivas. Pequeña hernia hiatal, sin cambios.
Impresión diagnóstica: Tromboembolismo pulmonar de aspecto agudo de la arteria lobar inferior izquierda con extensión parcial a sus ramas basales, sin evidencia de sobrecarga del ventrículo derecho ni imágenes categóricas de infarto pulmonar. Pequeño foco de aspecto inflamatorio - Infeccioso en lóbulo superior derecho.